HALLAZGOS:
Tráquea y bronquios principales permeables. Disminución del volumen pulmonar. Atelectasias lineales basales izquierdas. Cicatrices en segmento apical del lóbulo superior derecho. Pequeñas áreas de vidrio esmerilado y opacidades nodulares en ubicación subpleural en segmentos basales posteriores, laterales de ambos lóbulos inferiores y lingular superior. Cardiomegalia. Pericardio sin alteraciones. Superficies pleurales sin alteraciones. Grandes vasos mediastínicos de calibre y trayecto normales. La aorta ascendente mide 28 mm y la descendente 21 mm respectivamente. El tronco de la arteria pulmonar mide 25 mm. No se observan adenopatías mediastínicas aumentadas de tamaño. Nódulo tiroideo izquierdo de 10 mm. Esqueleto torácico sin alteraciones.

IMPRESIÓN DIAGNÓSTICA:
Focos de relleno alveolar en las áreas descritas que pudiesen tener origen infeccioso sin poder descartar fenómenos hipoventilatorios. Atelectasias lineales basales izquierdas Cardiomegalia. Nódulo tiroideo izquierdo.